TC de tórax

Hallazgos:
Árbol tráqueo-bronquial principal permeable. Dilatación bronquial periférica en ambos lóbulos inferiores, más destacado a izquierda compatible con bronquiectasias. No se observa engrosamiento importante de pared bronquial, áreas de hipoperfusión ni impactación mucosa de la vía aérea distal. Grandes vasos mediastínicos de trayecto y calibre normal. Ateromatosis aórtica. Pulmones bien insuflados. En el lóbulo inferior derecho se observan dos nódulos de 2-3 mm y en el segmento lingular inferior se observa un nódulo de 4 mm No se observa linfonodos mediastínicos aumentados de tamaño. Corazón de tamaño normal. En la base del hemitórax izquierdo se observa una hernia de Bochdalek con contenido adiposo

Impresión:
Pequeños nódulos pulmonares de aspecto tomográfico indeterminado. Bronquiectasias basales bilaterales. Hernia de Bochdalek como hallazgo incidental.